Tomografía computada de tórax
Hallazgos: Se logra adecuado contraste de tronco de arteria pulmonar y de sus ramas lobares y segmentarias intrapulmonares. Se observa un defecto de llene a nivel de la rama para el LM y para el segmento basal anteromedial y lateral de la arteria pulmonar izquierda. El tronco de la arteria pulmonar mide 24 mm y la relación VD/VI es menor a 1. Árbol traqueo bronquial principal permeable. Parénquima pulmonar de estructura conservada, sin focos de condensación ni nódulos pulmonares mayores a 3 mm. Bandas atelectásicas bibasales. Grandes vasos mediastínicos de calibre normal. Corazón de tamaño normal. Pericardio sin alteraciones.
Impresión: Signos de tromboembolismo pulmonar segmentario sin signos de sobrecarga derecha.